HALLAZGOS: Árbol traqueo-bronquial principal permeable. Minimo enfisema paraseptal derecho Banda atelectasicas subsegmentarias hacia los segmentos laterales del lóbulo medio, lingular inferior y basales posteriores. Opacidades pleuropulmonares apicales, de aspecto cicatricial, sin cambios. Persisten opacidades en vidrio esmerilado con patrón en mosaico hacia los segmento basales, de predominio a derecha, visibles desde el año 2019. No se observa derrame pleural ni pericardico. Ha aparecido una opacidad nodular alargada en el segmento anterior del lóbulo superior derecho (imagen 162) que impresiona corresponder a impactación mucosa en la vía aérea. Corazón de tamaño normal. Grandes vasos mediastínicos de trayecto y calibre normales. Ateromatosis aortica parcialmente calcificada, en arco aórtico, aorta descendente, vasos supraaorticos. No se observan linfonodos mediastínicos aumentados de tamaño. Esqueleto torácico sin evidencia de lesiones óseas destructivas. Persiste foco de enostosis en el quinto cuerpo vertebral dorsal Clips quirúrgicos en lecho vesicular.
IMPRESIÓN DIAGNÓSTICA: Examen sin evidencia de diseminación torácica.